DESCRIPCIÓN DE HALLAZGOS:
Tráquea y bronquios principales permeables, de calibre normal. Pulmones adecuadamente insuflados. Nódulos en vidrio esmerilado de 4 mm, uno en segmento superior del lóbulo inferior derecho (imagen 97) y otro en segmento basal lateral del lóbulo inferior izquierdo (imagen 120). No se observa nódulos de morfología sospechosa. Sin condensación, derrame pleural ni neumotórax. Trazas de enfisema centrolobulillar. Atelectasias basales bilaterales. Adenopatías paraesofágicas, de mayor tamaño a derecha de 8 mm. No se observa otros linfonodos mediastínicos mayores de 10 mm tampoco adenopatías axilares. Corazón de tamaño normal. Grandes vasos mediastínicos de trayecto normal, permeables .Ateromatosis aórtica parcialmente calcificada. Nódulo sólido mamario derecho en la unión de cuadrantes externos, aproximadamente 28 x 31 mm, bien delimitado. A nivel de T8 se observa una masa de partes blandas vertebral y paravertebral izquierda, de bordes bien definidos, mide aproximadamente 42 x 33 mm en sus mayores dimensiones en el plano axial, infiltra el cuerpo vertebral y los elementos posteriores vertebrales izquierdos, y se introduce al canal raquídeo comprometiéndolo en su totalidad a este nivel. Foco esclerótico en el cuerpo vertebral T6, inespecífico. Otras pequeñas lesiones hipodensas en algunos cuerpos vertebrales y elementos posteriores. Acuñamiento de cuerpo vertebral T11. Secuelas de fracturas costales anteriores laterales. Pequeña hernia hiatal por deslizamiento.

IMPRESIÓN:
Masa sólida vertebral y paravertebral dorsal inferior, con extensión al canal raquídeo, de aspecto metastásico. Otras lesiones hipodensas vertebrales, que puede ser origen secundario. Nódulo sólido mamario derecho. Pequeñas adenopatías paraesofágicas. Ateromatosis aórtica.